TC de tórax
Descripción de hallazgos: Examen técnicamente adecuado, con buena opacificación de la arteria pulmonar y sus ramas. No se observan defectos de llene en el árbol arterial pulmonar compatibles con trombos. Tronco de la arteria pulmonar de 30 mm de diámetro. Cámaras cardiacas de tamaño conservado, con relación VD/VI < 1. Grandes vasos mediastínicos sin alteraciones. Como variante anatómica se identifica tronco bovino. Linfonodo subcarinal de 10 mm y algunos linfonodos hiliares derechos de hasta 7 mm. No se identifican otros linfonodos mediastínicos aumentados de tamaño. Superficies pleurales y pericardio sin alteraciones. Árbol traqueo-bronquial principal permeable. Pulmones adecuadamente insuflados, sin imágenes de condensación ni nódulos sospechosos. Finas atelectasias subsegmentarias bibasales. Esqueleto torácico sin lesiones traumáticas ni destructivas evidentes.
Impresión: Examen sin evidencias de tromboembolismo pulmonar. Aumento del calibre del tronco de la arteria pulmonar. Adenopatías subcarinal e hiliares derechas.